TOMOGRAFÍA COMPUTADA DE TÓRAX
HALLAZGOS: Árbol tráqueo-bronquial principal permeable. Grandes vasos mediastínicos de trayecto y calibre normal. Bandas atelectásicas bibasales, sin sombras de condensación. Pequeño nódulo calcificado de 2 mm en lóbulo superior derecho. No se observa derrame pleural. No se observa linfonodos mediastínicos aumentados de tamaño. Corazón de tamaño normal.
IMPRESIÓN: Sin evidencia de diseminación torácica de primario conocido. Pequeño granuloma calcificado.